Hallazgos: Extenso derrame pleural izquierdo. Condensación y colapso global del lóbulo inferior del pulmón izquierdo por atelectasia pasiva. Derrame pleural de leve a moderada cuantía a derecha. No se demuestra engrosamiento ni realce de las hojas pleurales con el medio de contraste. No se observa linfonodos mediastinicos mayores de 10 mm en el eje mayor. Dilatación de esófago con abundante contenido en su lumen. Provoca importante compresión sobre la aurícula izquierda. Las restantes cámaras cardiacas se observan de tamaño normal.